TC de tórax

Descripción de hallazgos:
Vía aérea principal permeable. No se observan imágenes de condensación en el parénquima pulmonar. Algunas finas bandas atelectásicas en lóbulos superiores y lóbulo inferior derecho. Nódulo paracisurales derechos con aspecto de linfonodos intrapulmonares (imagen 187). Otro nódulos sólido calcificado de 3 mm en lóbulo medio (imagen 214). No se observa derrame pleural ni neumotórax. Superficies pleurales sin alteraciones. Corazón de tamaño normal. Grandes vasos mediastínicos de trayecto normales. La arteria pulmonar mide 31 mnm de diámetro. La aorta presenta calibre normal. No se observa derrame pericárdico. No se identifican linfonodos mediastínicos ni hiliares aumentados de tamaño. No se observa alteraciones del esqueleto óseo.

Impresión:
No se observan focos de condensación. Finas bandas ateléctásicas en lóbulos superiores. Pequeños nódulos pulmonares paracisurales con aspecto de linfonodos pulmonares.